HALLAZGOS:
Vía aérea central permeable. Parénquima pulmonar poco insuflado, opacidad hipo ventilatoria basal posterior, que revierte parcialmenteal adquirir en prono, con escasas opacidades lineales subpleurales residuales. Nódulo de 5 mm en lóbulo inferior derecho (imagen 203 ). Nódulo en vidrio esmerilado del lóbulo inferior izquierdo de 4 mm (imagen 90). Tenues opacidades centrolobulillares en lóbulos superiores sugerentes de bronquiolitis respiratoria. Superficies pleurales, pericardio sin alteraciones. Corazón y vasos mediastino de calibre y trayecto conservados, ateroma leve del arco aórtico. Como variante de la arteria vertebral izquierda nace directamente del arco aórtico. No hay adenopatías hiliares, ni mediastínicas. En la estructura ósea torácica no se demostró lesión destructiva.

IMPRESIÓN DIAGNÓSTICA:
Nódulos pulmonares de naturaleza indeterminada. Ateromatosis aórtica. Signos de bronquiolitis respiratoria.